Informe de TC de tórax

Hallazgos:
Se obtiene adecuado contraste de la arteria pulmonar y de sus ramas, la cual presenta un diámetro de 24 mm. No se observan defectos de llene sugerentes de tromboembolismo. Corazón levemente aumentado de tamaño, la relación ventrículo derecho/izquierdo es menor a 1. No hay derrame pericardio. Aorta de trayecto y calibre habitual sin calcificaciones. No se observan adenopatías mediastinicas. Traquea y bronquios principales permeables. Pequeñas atelectasias subsegmentarias lineales en ambas bases pulmonares, mayor a derecha. No se observa derrame pleural ni neumotórax. Como hallazgo incidental se observa una lesión hipovascular de 10 mm. en el aspecto anterior del bazo. IMPERSION DIAGNOSTICA: Examen negativo para tromboembolismo pulmonar. Lesión focal esplénica de carácter indeterminado. Considerar hemangioma dentro de los diagnósticos diferenciales. Se sugiere estudio con tomografía computada de abdomen con contraste para adecuada caracterización.